TC de tórax
Descripción de hallazgos: Árbol traqueobronquial principal permeable. Grandes vasos mediastínicos sin alteraciones. No se observan linfonodos mediastínicos aumentados de tamaño. Cámaras cardiacas de tamaño normal. No se observan nódulos o masas pulmonares. Dos pequeños nódulos tiroideos hipodensos de 5 mm en el lobulo derecho.